INFORME DE TC DE TÓRAX

DESCRIPCIÓN DE HALLAZGOS:
Tráquea y bronquios permeables y de calibre normal. Pequeño quiste de 14 mm. en el segmento lateral del lóbulo medio. Nódulo pulmonar de 3 mm. en el segmento lateral del lóbulo inferior izquierdo, no calcificado. Grandes vasos de configuración normal. La aorta ascendente mide 29 mm. y la aorta descendente 23 mm. La arteria pulmonar principal mide 25 mm. Corazón de tamaño normal. Linfonodos hiliares y mediastínicos sin alteración. Pequeña hernia hiatal por deslizamiento. Nódulo mamario izquierdo espiculado.

IMPRESIÓN:
Pequeño nódulo en el lóbulo inferior izquierdo de naturaleza indeterminada. Hernia hiatal. Nódulo mamario izquierdo.